Antecedentes: Neoplasia de recto.
Hallazgos: Tráquea y bronquios permeables. No se observan focos de condensación ni nódulos sospechosos. Pequeños granulomas calcificados. No se observa derrame pleural. Leve dilatación de aorta ascendente, mide 41 mm en la región tubular. Placas de ateroma parietal aórtico. Arteria pulmonar de calibre conservado. Corazón de tamaño normal. No se observan adenopatías hiliares o mediastínicas. Ganglios mediastínicos calcificados. Hernia hiatal por deslizamiento. Linfonodos cervicales inferiores y axilares normales.
Impresión: Examen sin hallazgos sugerentes de diseminación en el tórax. Leve dilatación de aorta ascendente.